Informe de TC de tórax
Hallazgos: Síndrome febril, neumonía versus linfoproliferativo. Hallazgos. Vía aérea principal permeable. Opacidades de relleno alveolar y en vidrio esmerilado peribroncovasculares en los segmentos anterior y posterior del lóbulo superior derecho y de menor magnitud en el lóbulo superior izquierdo y en los segmentos superior y basal anterior del lóbulo inferior derecho. Leve derrame pleural bilateral, algo mayor a izquierda. Grandes vasos mediastínicos permeables y de calibre conservado. Extensas placas de ateroma parietales aórticas. Pequeño nódulo tiroideo izquierdo. No se observa linfonodos mayores de 10 mm, algunos calcificados en mediastino e hilio derecho. Corazón de tamaño normal, no se observa derrame pericárdico. Extensas calcificaciones coronarias y signos de revascularización miocárdica. Alambres de esternotomía continuos. No se observa lesiones óseas de aspecto agresivo.
Impresión diagnóstica: Focos de relleno alveolar y vidrio esmerilado bilaterales, con predominio en lóbulo superior derecho, de aspecto inflamatorio - infeccioso. Leve derrame pleural bilateral. Pequeño nódulo tiroideo izquierdo. Ateromatosis aortocoronaria, con signos de revascularización miocárdica.